Informe de TC de tórax
Hallazgos: Compromiso pulmonar difuso caracterizado por tractos fibrosos periféricos, bronquiectasias por tracción, leve disminución de volumen pulmonar, con panalización. Respecto a estudio precedente (mayo 2013), no observo cambios significativos de dicho compromiso pulmonar difuso. En el segmento anterior del lóbulo superior derecho y segmento lateral del lóbulo medio, persisten nodulos de 6 y 4 mm cada uno sin cambios desde año 2010, en segmento basal posterior del lóbulo inferior derecho, persiste también un nódulo de 6 mm, sin cambios. No hay derrame pleural ni pericárdico. No observo nuevos nódulos pulmonares sospechosos. La aorta torácica es de calibre normal, con algunas calcificaciones parietales. Calcificaciones de arterias coronarias. Arteria pulmonar de 34 mm.
Impresión: Control de enfermedad pulmonar difusa fibrosa, que no ha variado significativamente Nódulos pulmonares que no presentan variaciones significativas desde año 2010, lo que corresponde a comportamiento de nódulos benignos. Dilatación de arteria pulmonar.